TOMOGRAFÍA COMPUTADA DE TÓRAX

ANTECEDENTES CLÍNICOS:
Estudio de parasitosis versus neoplasia primaria. Déficit neurológico, masa intraaxial parietal derecha.

HALLAZGOS:
Vía aérea principal permeable. No se observa focos de condensación ni nódulos de carácter sospechoso. Superficie pleural lisa, sin derrame. Grandes vasos mediastínicos permeables y de calibre normal. Corazón de tamaño normal. No se observa derrame pericárdico. No se identifican adenopatías. Leve aumento difuso de tamaño de la glándula tiroides. No observo lesiones óseas infiltrativas.

IMPRESIÓN DIAGNÓSTICA:
Bocio difuso.